HALLAZGOS:
Árbol tráqueo-bronquial principal permeable. Grandes vasos mediastínicos de trayecto y calibre normal. Persisten los nódulos pulmonares bilaterales menores de 10 mm, que han disminuido de tamaño con respecto a estudios previos previo, sin aparición de nuevos nódulos. A modo ejemplo un nódulo de segmento superior del LID mide 4 mm. y en examen de 21 diciembre media 7 mm. Persiste ascenso del hemidiafragma derecho con disminución de volumen del lóbulo inferior y atelectasia pasiva. No se observa derrame pleural. No se observa linfonodos mediastínicos aumentados de tamaño. Corazón de tamaño normal.

IMPRESIÓN:
Nódulos pulmonares bilaterales de menor tamaño que en examen previo.